Informe de TC de tórax

Hallazgos:
Árbol traqueo-bronquial principal permeable. Pulmones adecuadamente insuflados, sin imágenes de condensación ni nódulos. Se ha resuelto el compromiso intersticial pulmonar previamente descrito. Pequeña opacidad nodular en la cisura menor con características de linfonodo típico, estable. Superficies pleurales sin engrosamientos o derrame. Grandes vasos mediastínicos de trayecto y calibre normales. Corazón de tamaño normal. No se observan adenopatías hiliares o mediastínicas. Estructura ósea sin lesiones destructivas o infiltrativas.

Impresión diagnóstica:
Control de cáncer testicular, sin signos de diseminación torácica. Resolución del compromiso pulmonar intersticial.